TC de tórax

Hallazgos:
La masa mediastínica anterior ha disminuido levemente de tamaño al comparar con estudio previo, mide 9.2 x 9.2 cm en los diámetros transversal y antero posterior. En el diámetro longitudinal mide 13 cm. Este diámetro es parcialmente comparable con el estudio anterior. En el espesor de esta lesión se observan varias áreas de menor densidad que pueden corresponder a cambios quísticos o focos de necrosis. Esta masa se ha extendido un poco hacia la región posterior y superior envolviendo el nacimiento del tronco de la arteria subclavia izquierda. El tronco venoso innominado no es visible. Esta masa contacta con la vena cava, el cayado aórtico y parte de la arteria pulmonar izquierda, sin evidentes signos de invasión de estas estructuras. En la cadena mamaria derecha se observan algunas adenopatías, la mayor de ellas de 1.4 cm. En el segmento apical del lóbulo superior izquierdo ha aparecido una lesión cavitada de 2.9 x 2.2 cm con una pared de 4 mm de grosor, que se asocia a disminución de volumen de este lóbulo y varios nódulos periféricos adyacentes pequeños, algunos con morfología de árbol en brote. En la región anterior de este mismo lóbulo se visualiza una pequeña condensación subpleural. El diafragma izquierdo esta ascendido con aspecto de una parálisis diafragmática y el lóbulo inferior disminuido de volumen en forma secundaria. En el pulmón derecho se visualizan áreas de aumento de densidad en vidrio esmerilado y opacidades lineales, inespecíficas. Discreto derrame pleural izquierdo. Corazón de tamaño normal. Foco de enostosis en el cuerpo vertebral de T8.

Impresión:
Timoma en tratamiento con leve disminución de tamaño al comparar con estudio previo. Aparición de un foco de condensación cavitado en el lóbulo superior izquierdo con pequeños nódulos adyacentes que plantean el diagnóstico de una enfermedad infecciosa oportunista ¿TBC? Parálisis diafragmática asociado a atelectasia pasiva del lóbulo inferior izquierdo.